TC de tórax

Descripción de hallazgos:
Árbol tráqueo-bronquial principal permeable. Grandes vasos mediastínicos de trayecto y calibre normal. Aorta con calcificaciones parietales. Pulmones bien insuflados, sin sombras de condensación. Nódulo calcificado de 2mm de diámetro en segmento superior del lóbulo inferior derecho. Nódulo de 2mm de diámetro en segmento superior del lóbulo inferior izquierdo. Nódulo de 4mm de diámetro en segmento lateral del lóbulo medio. Pequeña banda atelectásica de aspecto residual en segmento posterior del lóbulo superior derecho Enfisema paraseptal y centrolobulillar. No se observa derrame pleural. No se observa linfonodos mediastínicos aumentados de tamaño. Corazón de tamaño normal. Clips de sutura metálica en esofagoyeyunoanastomosis. Estructura ósea sin alteraciones

Impresión:
Nódulo calcificado en segmento descrito de características benignas Dos nódulos menores de 4mm de diámetro en segmentos superiores de ambos lóbulos inferiores, de naturaleza indeterminada. Enfisema. Ateromatosis cálcica aortica.